Tomografía computada de tórax
Descripción de hallazgos: Árbol tráqueo-bronquial principal permeable. Pulmones bien insuflados, sin sombras de condensación. Los 2 nódulo con atenuación en vidrio esmerilado descritos en TC previa no presentan variaciones de tamaño significativas. Nódulo sólido subpleural del segmento apicoposterior del lóbulo superior izquierdo de 4 mm, visible en examen previo, sin variaciones. Pequeño nódulo de 3 mm en el segmento anterior del lóbulo superior izquierdo, completamente calcificado, de aspecto benigno. Lesión quística de 11 mm en el segmento basal posterior del lóbulo inferior izquierdo. Fina banda lineal en el lóbulo medio de aspecto residual. No se observa derrame pleural. No se observa linfonodos mediastínicos aumentados de tamaño. Corazón de tamaño normal. Ateromatosis cálcica de aorta y arterias coronarias.
Impresión diagnóstica: Nódulos pulmonares bilaterales en vidrio esmerilado, sin variaciones respecto a examen previo. Lesión quística en el lóbulo inferior izquierdo. Ateromatosis cálcica aórtica y de arterias coronarias.